TC de tórax
Hallazgos: Examen técnicamente adecuado, con buena opacificación de la arteria pulmonar y sus ramas. No se observan defectos de llene en el árbol arterial pulmonar compatibles con trombos. Tronco de la arteria pulmonar de 22 mm de diámetro. Resto de los grandes vasos mediastínicos de trayecto y calibre normal. Leve dilatación de la aurícula izquierda. Resto de las cámaras cardiacas de tamaño conservado, con relación VD/VI < 1. Sin derrame pericárdico. Árbol traqueo-bronquial principal permeable. Vidrio esmerilado en todo los lóbulos pulmonares, de predominio periférico asociado a dilatación bronquial. Foco de condensación también de predominio periférico de mayor extensión en lóbulo inferior derecho y en menor medida en ambos lóbulos superiores y segmento superior del lóbulo inferior izquierdo. Adenopatía hiliar derecha de 12 mm., de aspecto reactivo. No identifico derrame pleural ni neumotórax. Esqueleto torácico sin lesiones de aspecto agresivo. Cálculo de 4 mm en grupo calicial superior a derecha, sin hidronefrosis.
Impresión diagnóstica: Examen sin evidencias de tromboembolismo pulmonar. Neumonía multifocal con patrón altamente sugerente de COVID-19. Leve dilatación de la aurícula izquierda. Adenopatía hiliar derecha de aspecto reactivo. Nefrolitiasis derecha, no obstructiva.